HALLAZGOS:
Tráquea y árbol bronquial permeable. Bronquiectasias cilíndricas basales derechas. Engrosamiento parietal difuso bronquial e impactación mucosa a nivel de bronquios subsegmentarios bilaterales, de predominio en lóbulos inferiores. Bronquiectasia del lóbulo superior derecho con opacidades en vidrio esmerilado centrolobulillares aisladas. Atelectasias lineales en ambos lóbulos inferiores. Bronquiectasia aislada apical izquierda. No se observan focos de condensación, signos evidentes de atrapamiento aéreo ni nódulos sospechosos. No se observa derrame pleural ni neumotórax. Corazón de tamaño normal. Pericardio sin alteraciones. Grandes vasos mediastínicos de trayecto y calibre conservados. El tronco de la arteria pulmonar mide 27 mm. Ateromatosis calcificada del arco aórtico. Linfonodos mediastínicos de tamaño y morfología conservada, algunos con calcificaciones difusas a nivel paratraqueal inferior derecho. Esófago sin alteraciones. Espondilosis dorsal. No se observan lesiones óseas de aspecto agresivo. Pared torácica sin alteraciones.

IMPRESIÓN:
Moderados signos inflamatorios bronquiales. Bronquiectasias en el lóbulo superior y lóbulo inferior derecho, y aislada en el lóbulo superior izquierdo Ateromatosis aórtica.